Informe de TC de tórax
Antecedentes: Adenopatías.
Hallazgos: Vía aérea principal permeable. No se observa focos de condensación ni nódulos pulmonares. Tampoco derrame pleural. Grandes vasos mediastínicos permeables y de calibre normal. Corazón de tamaño normal, no se observa derrame pericárdico. No se observa adenopatías mediastínicas, hiliares ni axilares según criterio de tamaño. Sin lesiones óseas de carácter agresivo.
Impresión: Sin hallazgos patológicos.